Informe de TC de tórax
Hallazgos: Tráquea y bronquios principales permeables, sin lesiones intra luminales. Dilataciones bronquiales cilíndricas en bronquios segmentarios de ambos lóbulos inferiores. Hay significativa disminución del relleno alveolar multifocal que era visible en el estudio previo, persistiendo opacidades pulmonares lineales, y reticulares, de distribución preferente peri bronco vascular, con respeto de los senos costofrénicos. Derrame pleural izquierdo de leve cuantía. No observo neumotórax ni neumomediastino. Escasas opacidades nodulares en ambos campos. Corazón y vasos del mediastino de calibre y trayecto normal, calcificaciones aórticas y coronarias. Leve derrame pericárdico.
Impresión: Disminución de las opacidades pulmonares de relleno alveolar multifocal. Persistencia de compromiso pulmonar difuso, con fibrosis, muy probablemente secundario a colagenopatía de base. Leve derrame pleural. No observo nuevas opacidades pulmonares. Ateromatosis aorto coronaria.